TC de tórax
Hallazgos: Vía aérea principal permeable. Traqueostomía con cánula con extremo a aproximadamente 74 mm. de la carina. Leve engrosamiento concéntrico de la traquea en la región subglótica. No se observa focos de condensación ni nódulos pulmonares sospechosos. Tenues opacidades en vidrio esmerilado peribroncovasculares en el lóbulo superior derecho, inespecíficas. Enfisema pulmonar centrolobulillar y paraseptal leve. Pequeño nódulo calcificado de 4 mm. en el segmento apical del lóbulo superior derecho, benigno. Imagen quística de 22 mm. paramediastínica en el superior izquierdo. No se observa derrame pleural. Atelectasia subsegmentaria bibasales. Grandes vasos mediastínicos de trayecto y calibre conservados. Corazón de tamaño normal. Linfonodos mediastínicos paratraqueales superiores e inferiores bilaterales, subcarinales e hiliares derechos de hasta 8 mm. en la región hiliar derecha. Esqueleto óseo torácico sin lesiones destructivas. Foco de esclerosis en la tercera costilla izquierda. Masa sólida adyacente a la laringe, por sobre la traqueostomía, concordante con diagnóstico de referencia.
Impresión: Leve engrosamiento concéntrico de la traquea en la región subglótica. Enfisema pulmonar. Masa neoplásica laringea concordante con diagnóstico de referencia.